TC DE TÓRAX
DESCRIPCIÓN DE HALLAZGOS: Árbol tráqueo bronquial principal permeable. No se observa foco de condensación. Nódulo subsólido de 4 mm en segmento apical de LSD, sin variaciones. Opacidad nodular de 5 mm en LID con calcificación central, de aspecto benigno y granuloma calcificado en LII, sin cambios. Superficies pleurales y pericardio sin alteraciones. Corazón de tamaño normal. Placas cálcicas en vasos coronarios Grandes vasos mediastínicos de calibre y trayecto conservados. Ateromatosis cálcica de cayado, aorta descendente y vasos supraaórticos. No se observa linfonodos mediastínicos aumentados de tamaño. En región paratraqueal inferior izquierda se observa una imagen hipodensa que impresiona estar relacionada con la pared del esófago, de contornos bien definidos, sin alteraciones inflamatorias asociadas, actualmente sin nivel líquido en su interior. No se observa engrosamientos parietales esofágicos. Formación nodular con contenido líquido en la base de diafragmática derecha, que puede corresponder a un pequeño quiste, un defecto o lobulación diafragmática, sin cambios significativos. Esqueleto torácico sin lesiones traumáticas ni infiltrativas evidentes. Columna dorsal con cambios degenerativos.
IMPRESIÓN: Examen sin hallazgos sugerentes de diseminación en el tórax. Ateromatosis cálcica aorto-coronaria y de vasos supraaórticos. Formación hidroaérea en el mediastino medio que impresiona corresponder a un divertículo esofágico.